Hallazgos: La masa del lóbulo inferior derecho permanece de similar tamaño y características, mide 4 x 1.7 cm. No observo derrame pleural. Los diminutos nódulos visibles en lóbulo superior izquierdo y basal posterior del lóbulo inferior derecho no han variado. No se observa otros nódulos pulmonares. No se observa adenopatías mediastínicas. No han variado las lesiones óseas escleróticas.
Impresión: Control de enfermedad neoplásica diseminada, sin variaciones significativas respecto a control previo.